HALLAZGOS:
Derrame intracisural a derecha. También se observa un componente de derrame libre basal y posterior asociado a atelectasia pasiva del parénquima pulmonar adyacente. También se observa pequeño foco de condensación posiblemente por fenómenos hipoventilatorios en el lóbulo inferior izquierdo. Tubo endotraqueal en posición adecuada. Prótesis femoral aórtica. Catéter de arteria pulmonar en rama interlobar derecha. Catéter de hemodiálisis con su extremo distal insinuándose en aurícula derecha. Línea venosa derecha en vena cava superior. Acúmulo de secreciones en el bronquio fuente derecho y bronquio intermedio.